Descripción de hallazgos:
Árbol traqueo-bronquial principal permeable. Leve ascenso del hemidiafragma izquierdo. Pulmones sin imágenes de condensación ni nódulos sospechosos. Leve enfisema paraseptal y en menor medida centroacinar, de predominio en lóbulos superiores. Superficies pleurales y pericardio sin alteraciones. Corazón de tamaño normal. Grandes vasos mediastínicos de trayecto y calibre normales. No se observan linfonodos mediastínicos mayores de 10 mm. Aumento de volumen de la glándula tiroides, con algunos linfonodos adyacentes. Esqueleto torácico sin lesiones.

Impresión:
Leve enfisema pulmonar. Bocio . Se sugiere estudio dirigido con ultrasonido.